Informe de TC de tórax
Descripción de hallazgos: Aumento de calibre de la porción intratorácica de la tráquea y bronquios principales, los cuales se observan permeables. Opacidades reticulares intralobulillares bilaterales, de distribución periférica, asociadas a bronquiolectasias por tracción, de discreta mayor cuantía que en examen previo, especialmente en lóbulos inferiores y lóbulo medio. Se observa además engrosamiento pleural en los lóbulos superiores. No se observa fenómenos categóricos de panalización. No se observa imágenes de condensación ni nódulos de aspecto sospechoso. Nódulos calcificados benignos de 6 mm en ápices y otro en el segmento basal posterior del lóbulo inferior derecho. Corazón de tamaño normal. No se observa derrame pericárdico. Grandes vasos mediastínicos de trayecto y calibre normales. Ateromatosis calcificada de la aorta, vasos supra-aórticos y arterias coronarias. Linfonodos mediastínicos paratraqueales e infracarinales de hasta 9 mm. No se observa derrame pleural. Esqueleto torácico sin evidencias de lesión ósea destructiva.
Impresión diagnóstica: Enfermedad pulmonar difusa fibrótica inconsistente con UIP, con discreta progresión. Dadas sus características, considerar dentro de las posibilidades una fibroelastosis pleuropulmonar. Ateromatosis aortocoronaria.